Hallazgos: Árbol traqueo-bronquial principal permeable. Opacidades nodulares pulmonares que tienden a agruparse en el lóbulo medio, predominantemente de ubicación peribronquial y subpleural, el mayor de ellos de 9 mm. Estos nódulos eran visibles tenuemente en tomografía de abdomen disponible del año 2012 Además se observan dos pequeños nódulos en lóbulos inferiores sin cambios al comparar con estudio anterior. Superficies pleurales y pericardio sin alteraciones. Corazón de tamaño normal. Grandes vasos mediastínicos de trayecto y calibre normales. Linfonodos mediastínicos de tamaño normal. Linofonodo axilar a izquierda de 14 mm, con preservación de su hilio graso. Esqueleto torácico sin alteraciones significativas.
Impresión: Opacidades nodulares agrupadas en el lóbulo medio que sugieren un compromiso infeccioso a este nivel, entre los cuales cabe destacar una micobacteria atípica. Se sugiere controlar.